TC DE TÓRAX

HALLAZGOS:
Árbol traqueo-bronquial principal permeable. No se observa focos de condensación ni nódulos sospechosos. Nódulos calcificados bilaterales menores de 4 mm, de aspecto benigno. Leve enfisema paraseptal y trazas de centroacinar. Grandes vasos mediastínicos permeables y de calibre normal. Tronco de la arteria pulmonar mide 23 mm. Superficies pleurales sin alteraciones. Corazón de tamaño normal. Pericardio fino. No se observan linfonodos mediastínicos ni axilares aumentados de tamaño. Cambios postquirúrgicos de gastrectomía, con ascenso de anastomosis esófago-yeyunal al tórax, asociado a abundante contenido líquido en esófago torácico. Aumento de tamaño del lóbulo tiroideo izquierdo, a expensas de múltiples nódulos de hasta 17 mm. Esqueleto torácico sin lesiones traumáticas o destructivas.

IMPRESIÓN:
Sin evidencia de diseminación torácica del primario conocido. Leve enfisema pulmonar. Bocio tiroideo multinodular.